Tomografía computada de tórax

Hallazgos:
Tráquea y bronquios principales permeables. No se identifica focos de condensación en el parénquima pulmonar en forma bilateral. Nódulo pulmonar calcificado de 8 mm. de diámetro en segmento medial del lóbulo medio. No se observa derrame pleural. Aorta de calibre habitual, con algunas placas de ateroma calcificadas en su pared. No se identifican linfonodos mediastínicos mayores de 10 mm. de diámetro. Corazón de tamaño normal. Mínimo derrame pericárdico.

Impresión diagnóstica:
Nódulo pulmonar derecho, benigno.